Descripción de hallazgos:
Adecuada contraste arteria pulmonar y ramas principales. No se observa defectos de lleno sugerentes de trombos. Tronco de la arteria pulmonar de calibre normal, mide 22 mm. Cámaras cardíacas de tamaño conservado, con una relación en VD - VI menor de 1. Aorta torácica permeable y de calibre normal. Masa sólida mediastínica e hiliar derecha de aproximadamente 6,3 x 5,2 x 5.7 cm en su mayores dimensiones en el plano axial, que determina moderado desplazamiento de las estructuras de la línea media hacia la izquierda y obstrucción del bronquio fuente derecho. Atelectasia de LM y LID, sin presentación de sus respectivos bronquios. Los bronquios de LSD se encuentran de paredes engrosadas y con abundante contenido hipodenso. Opacidades en vidrio esmerilado centrales en LSD y de menor cuantía periféricas en el LII. La tráquea se encuentra permeable, sin embargo, se ubica desplazada hacia la izquierda y no hay un claro plano de clivaje entre su pared lateral derecha y la masa antes descrita. Leve derrame pleural derecho. Linfonodos aumentados de tamaño cervicales inferiores y paratraqueales superiores derechos hasta 29 mm. Esqueleto torácico sin lesiones destructivas.

Impresión:
Examen sin evidencias de tromboembolismo pulmonar. Masa mediastínica e hiliar derecha, posiblemente conglomerado de adenopatías, asociada a atelectasia de LM y LID y con posible extensión a la pared de la tráquea. Adenopatías cervicales inferiores y mediastínicas derechas. Leve derrame pleural derecho. Opacidades en vidrio esmerilado en LSD y LII, inespecíficas, pudieran ser de origen inflamatorio.